Tomografía computada de tórax
Hallazgos: Árbol traqueobronquial principal permeable. Lesión quística de 15 mm, de paredes finas, en segmento basal lateral derecho, aislado, que no ha variado significativamente. No se observan nódulos pulmonares. Superficies pleurales y pericardio sin alteraciones. Corazón de tamaño normal. Grandes vasos mediastínicos de trayecto y calibre conservado. No se observa adenopatías mediastínicas. Esqueleto torácico sin lesiones infiltrativas. Pequeños nódulos hipodensos tiroideos.
Impresión diagnóstica: Sin evidencias de diseminación en el tórax. Quiste pulmonar derecho, sin cambios. Pequeños nódulos tiroideos.